TC de tórax

Hallazgos:
Árbol tráqueo-bronquial principal permeable. No se visualizan nódulos pulmonares mayores de 4 mm ni focos de condensación. Mínimo enfisema centrolobulillar en lóbulos superiores. Bandas atelectásicas bibasales y en língula. No se observa derrame pleural. No se observan adenopatías mediastínicas. Linfonodo axilar izquierdo de 13 mm, inespecífico. Corazón de tamaño normal. Grandes vasos mediastínicos de trayecto y calibre normales. Calcificaciones en la pared aórtica y troncos supraaórticos. No se observan lesiones óseas traumáticas o destructivas en tórax. Hernia hiatal por deslizamiento.

Impresión diagnóstica:
Examen sin hallazgos de diseminación neoplásica en tórax. Mínimo enfisema pulmonar. Ateromatosis aórtica y de troncos supraaórticos.